Tomografía computada de tórax
Descripción de hallazgos: Árbol tráqueo-bronquial principal permeable. Pulmones bien insuflados, sin imágenes de condensación. Pequeño nódulo calcificado de aspecto benigno en el lóbulo superior derecho (imágen 66). Discreto engrosamiento del intersticio periférico basal izquierdo de aspecto inespecifico. Grandes vasos mediastínicos de trayecto y calibre normal. Placas de ateroma calcificado aorto-coronario. No se observa placas en aorta ascendente. No se observa derrame pleural ni derrame pericárdico. Linfonodos paratraqueal e hiliar derechos parcialmente calcificados. No se observa linfonodos mediastínicos aumentados de tamaño. Corazón de tamaño normal. Esqueleto óseo sin evidencia de lesiones destructivas ni infiltrativas. Hernia hiatal. Disminución de la densidad hepática en forma difusa, compatible con infiltración grasa. Nefrolotiasis derecha.
Impresión diagnóstica: Ateromatosis aorto-coronaria. Hernia hiatal. Esteatosis hepática. Nefrolitiasis derecha.